Descripción de hallazgos: El pequeño nódulo de 3 mm. ubicado en el segmento apical del lóbulo superior derecho y los dos nódulos ubicados en el segmento anterior del lóbulo inferior no presentan cambios de morfología ni tamaño. No se observan otros nódulos. Superficies pleurales normales. Grandes vasos de configuración y calibre normal Corazón de tamaño normal. No se observan linfonodos hiliares ni mediastínicos aumentados de tamaño. Catéter de quimioterapia con extremo en vena cava.
Impresión: Control Ca testicular. Pequeños nódulos pulmonares derechos sin cambios al comparar con estudio previo.